HALLAZGOS: Examen técnicamente adecuado, con buena opacificación de la arteria pulmonar y sus ramas. Se observan defectos de llene en el árbol arterial pulmonar compatibles con trombos, en la arteria interlobar derecha, las ramas segmentarias apical y posterior del lóbulo superior derecho, superior, medial y lateral del lóbulo inferior derecho y anteromedial y lateral de lóbulo inferior izquierdo. Tronco de la arteria pulmonar de calibre normal, mide 25 mm de diámetro. Relación VD/VI mayor 1, con leve desplazamiento del tabique interventricular hacia el ventrículo izquierdo Árbol tráqueo-bronquial principal permeable. Grandes vasos mediastínicos de trayecto y calibre normal. Pulmones hipoinsuflados, sin imágenes de condensación. No se observa derrame pleural. No se observa linfonodos mediastínicos aumentados de tamaño. Incidentalmente se observa Nefrolitiasis izquierda, en el grupo pielocalicial superior, de 3 mm, no obstructiva.
IMPRESIÓN DIAGNÓSTICA: Tromboembolismo pulmonar multisegmentario, con signos de sobrecarga ventricular derecha. Nefrolitiasis izquierda, no obstructiva.